Informe de TC de tórax
Hallazgos: Árbol traqueo-bronquial principal permeable. Pulmones adecuadamente insuflados, sin imágenes de condensación. Pequeño nódulo solido, redondeado, de 3 mm en el segmento apical del LSD de aspecto benigno. (imagen 33) Superficie pleural engrosada de forma focal, en la vecindad del segmento basal anteromedial del LII, cicatricial. Resto de superficie pleural sin alteraciones. No se observa derrame pleural. Pericardio sin alteraciones. Corazón de tamaño normal. Cambios de cirugía revascularización miocárdica. Leve ateromatosis botón aórtico Grandes vasos mediastínicos de trayecto y calibre normales. No se observan linfonodos mediastínicos aumentados de tamaño. Esqueleto torácico sin lesiones traumáticas ni infiltrativas evidentes. Esternón con cambios postquirúrgicos. Pequeño nódulo tiroideo izquierdo.
Impresión diagnóstica: Engrosamiento focal pleural basal izquierdo de aspecto residual. Aterosclerosis aórtica y coronaria.